Informe de TC de tórax

Hallazgos:
Cambios postquirúrgicos de lobectomía superior derecha. Leve aumento del espesor de la masa hiliar con centro hipodenso y que margina parcialmente el tercio inferior de la tráquea - carina y rodea el bronquio fuente derecho. Se instalado un stent en tráquea distal y ambos bronquios principales, observándose permeable y sin estenosis focales. Han aumentado en número y densidad las múltiples opacidades nodulares sólidas y en vidrio esmerilado bilaterales, de predominio en campo pulmonar derecho, los cuales se asocian a engrosamiento irregular septal. Particularmente en el lóbulo medio, se han agregado imágenes de condensación y relleno alveolar de distribución peribroncovascular y subpleural, asociando a marcado engrosamiento del intersticio peribroncovascular, disminución del volumen y dilatación bronquial leve. Mínimo líquido pleural derecho. No se observa derrame pleural izquierdo. Leve cantidad de líquido pericárdico. Corazón de tamaño normal. Ateromatosis coronaria, aórtica y de vasos supraaórticos. Grandes vasos mediastínicos de calibre conservado, sin cambios. No hay variación significativa en el tamaño de las adenopatías mediastínicas, hiliares ni en cadena mamaria interna derecha. Nódulos tiroideos hipodensos, sin cambios. No han aparecido nuevas lesiones en el esqueleto torácico.

Impresión diagnóstica:
Numerosas opacidades nodulares y engrosamiento irregular septal de predominio en campo pulmonar derecho sugerentes de compromiso secundario, el cual ha aumentado respecto a estudio previo. Imágenes de condensación y en vidrio esmerilado en lóbulo medio, que también pueden corresponder a compromiso secundario o bien post radioterapia. Leve aumento de tamaño de la masa hiliar, con stent traqueal y en bronquios fuentes, permeable. Adenopatías mediastínicas bilaterales, estables. Resto del estudio sin cambios significativos que consignar.